Tomografía computada de tórax

Hallazgos:
Tráquea y bronquios principales permeables. Parénquima pulmonar bien insuflado, de volumen y arquitectura normales. Nódulo sólido de 4 mm en lóbulo inferior izquierdo (imagen 211). Nódulo sólido de 5 mm en lóbulo inferior izquierdo (imagen 235). Con respecto a las imágenes disponibles del tórax inferior en una tomografía de abdomen del año 2015 los nódulos descritos aparecen de leve mayor tamaño. Leve enfisema pulmonar. Un nuevo corazón y vasos mediastínicos de calibre y trayecto normal, no observo adenopatías mediastínicas. Superficies pleurales, pericardio sin alteraciones. No hay adenopatías mediastínicas.

Impresión diagnóstica:
Nódulos pulmonares de naturaleza indeterminada, que han aumentado levemente de tamaño, considerar control con tomografía computada en 6 a 12 meses. Leve enfisema.